TC de tórax
Hallazgos: Árbol traqueo-bronquial principal permeable. Resolución total de las opacidades en vidrio esmerilado. No se observa focos de condensación ni nódulos sospechosos. Superficies pleurales y pericardio sin alteraciones. Corazón de tamaño normal. Grandes vasos mediastínicos de trayecto y calibre normales. Se ha retirado catéter venoso central. No se observan linfonodos mediastínicos aumentados de tamaño. Ginecomastia bilateral, estable. Disminución de la densidad hepática. No se observa lesiones óseas de aspecto agresivo.
Impresión: Resolución completa de la neumonía multifocal. Esteatosis hepática difusa.